Informe de TC de tórax

Descripción de hallazgos:
Examen técnicamente adecuado, con buena opacificación de la arteria pulmonar y sus ramas. No se observan defectos de llene en el árbol arterial pulmonar compatibles con trombos. Tronco de la arteria pulmonar de 29 mm de diámetro. Cámaras cardiacas de tamaño conservado, con relación VD/VI < 1. Grandes vasos mediastínicos sin alteraciones. Placas de ateroma parcialmente calcificados del arco aórtico, aorta descendente con algunas áreas con superficie irregular. Reservorio de quimioterapia pectoral derecho con extremo distal en situación subclavia a izquierda, sin cambios de posición. Se identifica estabilidad la gran masa neoplásica conocida lóbulo superior derecho, ampliamente descrita estudio previo, no hay cambios en el compromiso óseo del primer, segundo y tercer arco costal ipsilateral, de la invasión mediastínica con compromiso de la aorta ascendente y de la vena cava superior, sin evidenciarse cambios significativos. No se evidencian cambios respecto a la estenosis de arteria pulmonar derecha a nivel compromiso de las venas pulmonares ipsilaterales. Foco de condensación en segmento posterior del lóbulo superior derecho y en el segmento medial de lóbulo medio, sin cambios. Moderado derrame pleural derecho sin cambios. No se ha desarrollado derrame pleural izquierdo. Pericardio sin alteraciones. No Resto del estudio sin nuevos hallazgos de relevancia que consignar.

Impresión:
Examen sin evidencias de tromboembolismo pulmonar. Resto del estudio sin nuevos hallazgos de relevancia que consignar.